TC de tórax
Hallazgos: Examen técnicamente adecuado, con buena opacificación de la arteria pulmonar y sus ramas. No se observan defectos de llene en el árbol arterial pulmonar compatibles con trombos. Tronco de la arteria pulmonar de 27 mm de diámetro. Cámaras cardiacas de tamaño conservado, con relación VD/VI < 1. Grandes vasos mediastínicos de calibre y trayecto normales, con placas de ateroma calcificadas en aorta y en el origen de los vasos supraaórticos. No se observan linfonodos mediastínicos aumentados de tamaño. Derrame pleural bilateral con densidad líquida, moderado a derecha y leve a izquierda. No se observa derrame pericárdico. Árbol traqueo-bronquial principal permeable. No se observan imágenes de condensación ni nódulos de carácter sospechoso. Leve enfisema pulmonar centrolobulillar y paraseptal. Atelectasias pasivas subsegmentarias en ambas bases. Esqueleto torácico sin lesiones traumáticas ni infiltrativas evidentes. Enfisema de partes blandas de la pared torácica bilateral, más acentuada a izquierda. Catéter venoso central yugular derecho, con extremo distal en vena cava superior. Hernia hiatal, conteniendo parte del cuerpo y fondo gástrico. Enfisema subcutaneo bilateral
Impresión diagnóstica: Examen sin evidencias de tromboembolismo pulmonar. Derrame pleural bilateral, moderado a derecha e hiliares izquierdas. Leve enfisema pulmonar Ateromatosis aórtica. Hernia hiatal, sin signos de complicación.